Hallazgos: Se logra adecuado contraste a nivel de arteria pulmonar y ramas segmentarias. Defecto de llene central en una rama subsegmentaria del segmento basal posterior del lóbulo inferior izquierdo. Arteria pulmonar de calibre normal, mide 20 mm en la bifurcación. Cámaras cardiacas de tamaño normal, sin desviación de septo y con relación VD/VI menor a 1. Grandes vasos mediastínicos de trayecto y calibre normal. Árbol tráqueo-bronquial principal permeable. No se observan imágenes de condensación. Nódulo subpleural de 5 mm en el segmento basal posterior del lóbulo inferior derecho (imagen 231). No se observa derrame pleural. No se observa linfonodos mediastínicos aumentados de tamaño.
Impresión diagnóstica: Tromboembolismo pulmonar agudo en rama subsegmentaria del segmento basal posterior del lóbulo inferior izquierdo. Nódulo pulmonar derecho, de naturaleza indeterminada.